Informe de TC de tórax

Hallazgos:
Estudio realizado en tomógrafo computado de 128 canales, con gatillado electrocardiográfico en la raíz de la aorta torácica y adquisición en fase angiográfica. Se obtienen imágenes de calidad diagnóstica. Raíz de la aorta Válvula aórtica de velos engrosados y severamente calcificados, de morfología bicúspide que impresiona tipo Sievers 1. Calcificación anular protuyente de 6 mm. Calcificaciones en el plano valvular mitral. Aorta torácica. Leve dilatación de la aorta torácica ascendente, con mínima ateromatosis calcificada en el arco. Resto de los segmentos torácico de calibre normal. Medidas aproximadas: Aorta ascendente máximo 42 mm, arco aórtico 25 mm, aorta torácica descendente 22 mm y a nivel del diafragma.20 mm. Troncos vasculares supraaórticos de origen convencional, permeables, con pequeñas placas calcificadas en origen de tronco arterial braquiocefálico. Como variante anatómica la arteria vertebral izquierda nace desde el arco aórtico. Aorta abdominal Presenta placas ateromatosas calcificadas y otras hipodensas aisladas, sin placas de aspecto vulnerable. Las ramas viscerales (tronco celíaco, arterias mesentéricas superior e inferior y arterias renales se encuentran permeables, sin placas ateromatosas. Medidas aproximadas de la aorta suprarrenal 20 mm (máximo) y aorta infrarrenal 13 mm (mínimo). Medidas de la Raíz Aórtica: Diámetro del anillo Área del anillo Perímetro del anillo Senos de Valsalva Unión sinotubular Aorta ascendente Aorta abdominal diámetro máximo Aorta abdominal diámetro mínimo 21.5 x 24.9 mm 3,98 cm2 7, 59 cm 26 x 30 x 29 mm 26,6 x 29,3 mm 42 mm 20 mm 13 mm Distancia del ostium del tronco izquierdo al anillo: 13,9 mm, que nace inmediatamente por sobre la unión seno tubular. Distancia del ostium de la CD al anillo: 16,7 mm, con origen aproximadamente a 3 mm por sobre la unión seno tubular, aspecto filiforme y cercana al origen del tronco coronario izquierdo en este estudio no dirigido. Mejor ángulo de trabajo: - RAO 26 - CAU 33 Accesos ilíacos y femorales: Pequeñas placas ateromatosas no calcificadas que no determinan una estenosis significativa DERECHA Diámetro (mm) Calcificación Tortuosidad IZQUIERDA Diámetro (mm) Calcificación Tortuosidad Ilíaca común 8.4 Ausente Mínima Ilíaca común 8,5 Ausente Mínima Ilíaca externa 6,5 Ausente Mínima Ilíaca externa 5,9 Ausente Mínima Femoral común 6,5 Ausente Mínima Femoral común 6.0 Ausente Mínima Otros hallazgos. Cardiomegalia a expensas de las cámaras cardíacas izquierdas y signos de hipertrofia ventricular izquierda. El VI en cuatro cámaras mide 55 mm en diástole y 37 mm en sístole. La pared septal mide 17 mm de la pared lateral 12 mm. Dilatación auricular izquierda, con una área de 30 cm² medido en cuatro cámaras. Opacidades en vidrio esmerilado central peribroncovascular y de predominio hacia lóbulos inferiores, asociado a engrosamiento septal liso, posiblemente congestivo. Glándula tiroides aumentada de tamaño, con pequeños nódulos hipodensos bilaterales de hasta 9 mm. Hígado de contornos nodulares, con prominencia relativa del lóbulo izquierdo y lóbulo caudado, reflejando daño hepático crónico. Pequeña hernia hiatal y pequeñas varices periesofágicas. Algunas adenopatías retrocavas de hasta 10 mm. Divertículos de colon sin signos de complicación.

Impresión diagnóstica:
Esclerosis cálcica valvular aórtica de morfología bicúspide tipo Sievers 1. Accesos vasculares iliofemorales de amplitud suficiente en forma bilateral. Origen de ambas coronarias por sobre la unión seno tubular. Pudiera ser de utilidad estudio dirigido. Leve dilatación de la aorta ascendente (42 mm diámetro máximo). Cardiomegalia con signos de hipertrofia ventricular izquierda y leve dilatación auricular izquierda. Daño hepático crónico.